Informe de TC de tórax
Descripción de hallazgos: Vía aérea central permeable. Cambios postquirúrgicos en ambos lóbulos inferiores. Nódulos pulmonares bilaterales sin cambios con respecto a examen previo. No se observa derrame pleural. Calcificaciones pleurales en la base izquierda. Grandes vasos mediastínicos sin alteraciones. Corazón de tamaño normal, pericardio sin alteraciones. Linfonodos mediastínicos de tamaño normal. No se observa adenopatías axilares. Mastectomía izquierda. Esqueleto torácico sin lesiones destructivas.
Impresión: Nódulos pulmonares estables en tamaño.